Hallazgos:
Insuflación pulmonar adecuada. No se observa nódulos pulmonares. Densidades reticulares periféricas en el lóbulo superior derecho, posiblemente secuelas de neumonitis actínica. No se observa linfonodos mediastínicos aumentados de tamaño. El tronco venoso braquio cefálico se observa trombosado, observándose abundante circulación colateral que desemboca en la vena cava superior. El catéter de quimioterapia presenta su extremo distal a nivel de vena cava superior. No se observa lesión ósea. Cámaras cardíacas de tamaño normal.